INFORME DE TC DE TÓRAX
HALLAZGOS: Árbol tráqueo bronquial principal permeable. No se observa imágenes de condensación. Nódulo adosado a pleura de 7 mm en el segmento posterior del lóbulo superior derecho (imagen 114) y nódulo calcificado de 5 mm en el segmento basal posterior del lóbulo inferior derecho, sin cambios respecto a examen previo. Retículo intralobulillar en el segmento lateral del lóbulo medio, sin cambios, inespecífico. Persiste engrosamiento pleural focal con calcificaciones a derecha, sin variaciones. No se observa derrame pleural. Grandes vasos mediastínicos de calibre y trayecto normales, permeables. Corazón de tamaño normal. Pericardio sin alteraciones. No se observan linfonodos mediastínicos aumentados de tamaño. No se observa lesiones óseas traumáticas ni destructivas.
IMPRESIÓN DIAGNÓSTICA: Nódulos pulmonares derechos sin variación respecto a examen previo.